Hallazgos: Árbol traqueo-bronquial principal permeable. Persisten opacidades reticulares y el tenue vidrio esmerilado de distribución peribroncovascular y subpleural, asociados a bronquiectasias y bronquioloectasias por tracción y disminución de volumen de predominio en ambos lóbulos inferiores, mayor a derecha. Pequeños focos de condensación subpleurales en lóbulos superiores, mayor izquierda, de similares características que en estudio previo. Quiste aéreo de 17 mm en el lóbulo inferior izquierdo sin cambios. Nódulos pericisurales poligonales derechos sin cambio respecto al previo, con características de linfonodos intrapulmonares. No han aparecido nódulos pulmonares sospechosos. Superficies pleurales y pericardio sin alteraciones. Corazón de tamaño aumentado dependiente de cavidades derechas, sin cambios. Grandes vasos mediastínicos permeables. Tronco de la arteria pulmonar mide 30 mm, sin cambios. Pequeñas placas de ateroma en la pared del arco aórtico y en el origen de la arteria subclavia derecha. Adenopatía subaórtica de 13 mm, sin variaciones de tamaño ni morfología. Tiroides de tamaño normal, ha aparecido un pequeño nódulo tiroideo hipodenso derecho de 2,5 mm. Reservorio de quimioterapia en región pectoral derecha con extremo distal del catéter en unión cavo atrial. Esqueleto torácico sin lesiones de aspecto agresivo. Lesiones escleróticas de aspecto no agresivo en el cuarto y noveno arcos costales izquierdos, sin cambios.
Impresión: Adenopatía subaórtica. Cambios fibróticos bilaterales sin variaciones significativas respecto al estudio previo, de aspecto secuelar. Pequeño nódulo tiroideo derecho. Resto de estudio sin cambios significativos que consignar.